Tomografía computada de tórax

Hallazgos:
Árbol traqueo-bronquial principal permeable. Algunas secreciones en la vía aérea periférica. No se observa imágenes de condensación ni nódulos mayores a 4 mm. Pequeño quiste de aspecto enfisematoso de 11 mm en el segmento basal anteromedial del lóbulo inferior izquierdo. Superficies pleurales y pericardio sin alteraciones. Corazón de tamaño normal. Grandes vasos mediastínicos de trayecto y calibre normales. No se observa linfonodos mediastínicos aumentados de tamaño. Esqueleto torácico sin lesiones traumáticas ni infiltrativas evidentes. Pequeña hernia diafragmática tipo Bochdaleck, con contenido adiposo, de forma bilateral. Pequeños nódulos hipodensos tiroideos.

Impresión:
Control de Ca de recto, sin evidencia de diseminación intratorácica.